Informe de TC de tórax

Descripción de hallazgos:
Árbol traqueobronquial principal permeable. No se observan focos de condensación ni nódulos mayores de 3 mm. Tenue foco de opacidad en vidrio esmerilado en segmento basal posterior derecho. Superficies pleurales y pericardio sin alteraciones. Corazón de tamaño normal. No se observa derrame pericárdico. Calcificaciones en vasos coronarios. Grandes vasos mediastínicos de trayecto y calibre normales. Placas de ateroma calcificadas del arco aórtico, de la aorta descendente. Placa calcificada que se extiende desde la vena braquiocefálica derecha hasta su confluencia con la vena cava superior y puede corresponder a secuela de trombosis. No se observan linfonodos mediastínicos aumentados de tamaño. Esqueleto torácico presenta disminución generalizada de la mineralización ósea. Fracturas antiguas de arcos costales posteriores inferiores bilaterales. Líquido peritoneal perihepático y periesplénico. Extensas calcificaciones en ramas de la aorta abdominal visibles en este estudio.

Impresión:
Estudio sin evidencia de hemorragia alveolar actual. Pequeño foco en vidrio esmerilado en segmento basal posterior derecho, que pudiera ser de origen inflamatorio. Secuela de trombosis antigua de la vena braquiocefálica derecha. Ateromatosis aortocoronaria y de ramas abdominales visibles. Leve ascitis.